Tomografía computada de tórax
Hallazgos: Árbol traqueo bronquial principal de calibre conservado, con escasas secreciones a nivel traqueal. Atelectasias subsegmentarias pasivas basales izquierdas. No se observa foco de condensación ni nódulos mayores de 4 mm. Leve derrame pleural a izquierda. No se observa derrame pleural a derecha. Corazón de tamaño normal. Leve derrame y engrosamiento pericárdico, de contorno bien definido, sin imágenes nodulares asociadas.. Grandes vasos mediastínicos de calibre y trayecto conservado. No se observan linfonodos mediastínicos mayores de 10 mm de diámetro menor. Tiroides con aumento difuso de su tamaño. Esqueleto torácico sin lesiones traumáticas ni destructivas evidentes.
Impresión: Sin hallazgos sugerentes de una enfermedad neoplásica. Leve derrame pleural a izquierda. Leve derrame y engrosamiento pericárdico. Atelectasias subsegmentarias basales izquierdas.